TC de tórax
Hallazgos: En control actual se ha agregado presencia de adenopatías con realce heterogéneo y centro hipodenso en situación paracardíaca izquierda, que mide 26 x 17 mm. No identifico otras adenopatías en tórax. Árbol traqueo-bronquial principal permeable. No se observan imágenes de condensación ni nódulos pulmonares de aspecto sospechoso. Persiste banda atelectásica subsegmentaria en lóbulo inferior izquierdo, sin variación. Superficie pleural sin alteraciones. No se observa derrame pericárdico. Corazón de tamaño normal. Grandes vasos mediastínicos de calibre trayecto normales. Esqueleto torácico sin lesiones destructivas ni infiltrativas evidentes. Pequeña lesión esclerótica en onceava costilla izquierda, sin cambios. Esófago yeyuno anastomosis.
Impresión: Se han agregado adenopatías paracardíacas izquierdas, sugerentes de diseminación ganglionar secundaria.